Tomografía computada de tórax
Hallazgos: Árbol traqueo-bronquial principal permeable. Pulmones adecuadamente insuflados, sin imágenes de condensación ni nódulos sospechosos. Retículo subpleural en ambos lóbulos inferiores en zonas declive. Superficies pleurales y pericardio sin alteraciones. Corazón de tamaño normal. Grandes vasos mediastínicos de trayecto y calibre normales. Ateromatosis aórtica y vasos supraaórticos. Adenopatías paratraqueales derechas, subcarinales e hiliares de hasta 12 mm. Esqueleto torácico sin lesiones de aspecto agresivo. Pequeña hernia hiatal
Impresión: Adenopatías mediastínicas e hiliares, inespecíficas. Ateromatosis aórtica y de vasos supraaórticos. Pequeña hernia hiatal